Tomografía computada de tórax
Hallazgos: Masa cavitada central en el lóbulo superior derecho de aproximadamente 53 x 38 mm de diámetro. Engloba las estructuras del hilio e invade el mediastino, disminuyendo en forma significativa el calibre de tráquea distal y bronquios fuentes así como de las ramas broncovasculares del hilio (amputación de la vena pulmonar superior derecha). Forma un todo continuo con un conglomerado de adenopatías pretraqueales y subcarinales, con centro hipodenso sugerente de necrosis. Esta masa de adenopatías comprime el esófago. En el segmento posterior del lóbulo superior derecho se observa otra masa de 41 x 17 mm de diámetro que contacta la superficie pleural lo cual se observa engrosada a ese nivel.. Adenopatía hiliar izquierda y paraesofágica inferior. Engrosamiento nodular de la glandula SSRR izquierda. No se identifica derrame pleural ni pericárdico. Corazón de tamaño normal. Calcificación de arterias coronarias.
Impresión: Masa pulmonar excavada de aspecto neoplásico con invasión hiliar y mediastínica y lesión satélite en el mismo lóbulo con probable compromiso pleural. Adenopatía hiliar contralateral. Engrosamiento nodular de la glándula suprarrenal izquierda sospechosa de metástasis.